Informe de TC de tórax

Hallazgos:
Tráquea y bronquios principales permeables. Impactación mucosa traqueal. Disminución significativa de tamaño del nódulo pulmonar sólido en el segmento basal posterior del LID (Imagen 238), actualmente mide 11 mm (Previamente 19 mm). Ha aparecido una foco de condensación y bandas atelectásicas adyacente a él. Nódulo pulmonar solido de 4 mm en el segmento basal lateral del LII, sin cambios. Leve enfisema pulmonar paraseptal. Superficies pleurales y pericardio sin alteraciones. No han aparecido linfonodos mediastínicos ni hiliares mayores de 10 mm. Grandes vasos mediastínicos de calibre normal. Calcificaciones parietales aórticas y en el origen de los troncos supraaórticos. Corazón de tamaño normal. No se identifica lesiones óseas de aspecto infiltrativo. Catéter de reservorio para quimioterapia posicionado en región pectoral derecha, con extremo distal catéter en cava superior. Glándula tiroides aumentada de tamaño.

Impresión:
Disminución de tamaño del nódulo pulmonar basal derecho y estabilidad en tamaño del nódulo pulmonar basal izquierdo. Foco de condensación basal derecho. Bocio difuso. Ateromatosis aórtica.